Hallazgos:
Árbol traqueo-bronquial principal permeable. Grandes vasos mediastínicos de trayecto y calibre normales. Numerosos nódulos pulmonares bilaterales redondeados, que miden hasta 7 mm, algunos de ellos cavitados, de distribución al azar con predominio en lóbulos inferiores. Leve engrosamiento septal liso en ambos lóbulos superiores. No se observa derrame pleural ni pericárdico. No se identifican adenopatías mediastínicas. Corazón de tamaño normal.

Impresión:
Nódulos pulmonares bilaterales, que podrían corresponder a metástasis dada la presencia de lesión tumoral rectal.